Hallazgos:
Tráquea y bronquios principales permeables. Artefacto de movimiento clínica evaluación de las bases. No se observa imagen de condensación. Nódulo sólido de 6 mm (imagen 91) en segmento anterior del lóbulo superior derecho. Opacidades reticulares subpleural basal derecho que pudiese corresponder a fenómeno hipoventilatorio. Enfisema centrolobulillar y paraseptal de predominio apical. Corazón de tamaño normal. Calcificaciones en el plano valvular aórtico y mitral. Grandes vasos mediastínicos de trayecto calibre normal. Ateromatosis calcificada aórtica, de arterias coronarias y vasos supraaórticos, con estenosis aproximadamente un 60% del origen de la carótida común izquierda. Dilatación de arterias bronquiales con tronco de la arteria pulmonar de calibre normal. No se observa neumotórax ni derrame pleural. No se aprecia linfonodos mediastínicos aumentado de tamaño. Esqueleto torácico sin lesiones traumáticas ni destructivas evidentes. Esófago con contenido líquido.

Impresión diagnóstica:
Enfisema pulmonar. Nódulo pulmonar derecho. Se sugiere controlar. Ateromatosis aórtica, coronaria y de vasos supraaórticos, con estenosis del origen de la carótida común izquierda. Dilatación de arterias bronquiales.